TC de tórax
Hallazgos: Árbol traqueobronquial principal permeable. No se observan imágenes de condensación ni nódulos sospechosos. Escaso enfisema centrolobulillar en LSI. Imagen quística con contenido aéreo en el segmento basal lateral del LII, de 17 mm de diámetro. Nódulo solido de 3 mm en el segmento superior del LII. Superficie pleural y pericardio sin alteraciones. Grandes vasos mediastínicos de calibre y trayecto normales. Leve ateromatosis cálcica aórtica y de vasos supra aórticos. Corazón de tamaño normal. Calcificaciones coronarias. Linfonodos para cardiaco derecho y retroesofágico de 7 mm. No se observan lesiones traumáticas ni destructivas en el esqueleto toráxico.
Impresión: Estudio sin evidencia de diseminación de primario conocido. Leve enfisema en LSI. Ateromatosis aorto-coronaria y de vasos supra aórticos. Linfonodos paracardiaco derecho y retroesofágico de 7 mm.